Informe de TC de tórax
Hallazgos: En comparación con tomografía previa, el lumen de la tráquea distal y bronquios principales ha disminuido, a modo de ejemplo diámetro anteroposterior de la tráquea a nivel del arco aórtico es de 13 mm y en estudio previo era de 20 mm. También se observa significativo menor calibre del bronquio para el lóbulo superior izquierdo. El engrosamiento parietal traqueal ha disminuido y los linfonodos mediastínicos paratraqueales se observan de menor número y tamaño. No se han agregado lesiones nodulares pulmonares sospechosas ni áreas de condensación. Persisten algunas calcificaciones dendritiformes en ambas bases pulmonares mayor a derecha y pequeños nódulos no mayores de 2 mm bilaterales, sin variación. No se ha agregado derrame pleural. Calcificación pleural anterior izquierda sin cambios de 10 mm. Corazón de tamaño normal. Escasas calcificaciones en vasos coronarios. Arteria pulmonar de calibre conservado. Aorta de calibre y trayecto normales, con placas de ateroma calcificadas en las paredes. No se han agregado adenopatías mediastínicas ni axilares.. Linfonodos retrocrurales sin variación. Esqueleto torácico sin lesiones infiltrativas evidentes. En pared anterior del tórax, al comparar con estudio previo, se observa disminución de la atenuación de las partes blandas adyacentes a las articulaciones esternocostales.
Impresión: Disminución de los cambios de aspecto inflamatorio de la pared traqueal con respecto estudio previo. Considerar también dentro de las posibilidades una policondritis recidivante traqueo-bronquial. Ateromatosis aortocoronaria. Resto sin cambios.